Hallazgos:
Ascenso de fondo gástrico a través del hiato esofágico. Tráquea y vía aérea principal permeable. Pulmones hipoinsuflados, con áreas de menor insuflación en ambas bases hacia posterior, donde se identifican algunas bandas atelectásicas subsegmentarias. No se identifican focos de condensación ni sugerentes de contusión pulmonar. Nódulo subpleural de 14 mm basal derecho. Grandes vasos mediastínicos de configuración habitual. No se identifican lifonodos mediastínicos aumentados de tamaño.. Aorta torácica de calibre normal, con calcificaciones parietales. No se observan lesiones óseas traumáticas ni destructivas.

Impresión:
Bandas atelectásicas subsegmentarias en ambas bases pulmonares. Nódulo subpleural basal derecho Hernia hiatal por deslizamiento.